Informe de TC de tórax

Descripción de hallazgos:
Árbol traqueo bronquial principal permeable. No se observan imágenes de condensación. Leve enfisema centrolobulillar bilateral. Aumento de tamaño de algunos nódulos pulmonares, el del segmento anterior del lóbulo superior derecho, que actualmente mide 8 mm (previo 7mm) y del segmento anterior del lóbulo superior izquierdo, que actualmente mide 15 mm (previo 12mm) Los restantes nódulos, incluido el de mayor tamaño del lóbulo inferior derecho, permanecen de tamaño estable. No se observa derrame pleural ni neumotórax. No se observan linfonodos mediastínicos aumentados de tamaño. Persisten linfonodos supraclaviculares izquierdos prominentes, los que mantienen un tamaño menor a 10 mm. Grandes vasos mediastínicos de calibre normal. Ateromatosis cálcica aórtica y de troncos supraaórticos. Corazón de tamaño normal. Ya no es visible el derrame pericárdico presente en estudio anterior. Esqueleto óseo torácico sin alteraciones. Reservorio en pared torácica anterior izquierda, con catéter con extremo en vena braquicefálica, la que mantiene un calibre disminuido y sin opacificación con medio de contraste, hallazgos ya presentes en estudio previo.

Impresión diagnóstica:
Control de Ca de colon, con nódulos pulmonares bilaterales compatibles con implantes secundarios, dos de los cuales han aumentado de tamaño. Signos de trombosis crónica de vena braquiocefálica izquierda. Mínimo enfisema pulmonar.